Descripción de hallazgos: Examen técnicamente adecuado, con buena opacificación de la arteria pulmonar y sus ramas. Se observan defectos de llene central que comprometen la rama arterial pulmonar para el lóbulo inferior izquierdo, extendiéndose hacia las ramas para los segmentos basales del LII y el segmento inferior de la língula. Asocia la presencia de focos de condensación de base pleural y morfología en cuña, con similar distribución y que muestran realce heterogénea con el uso de contraste. Tronco de la arteria pulmonar de hasta 28 mm. Cámaras cardiacas de tamaño conservado, con relación VD/VI < 1. Restantes vasos mediastínicos sin alteraciones. No se observan linfonodos mediastínicos aumentados de tamaño. Superficies pleurales y pericardio sin alteraciones. Árbol traqueo-bronquial principal permeable. Esqueleto torácico sin lesiones de aspecto infiltrativo. Reservorio de quimioterapia en región pectoral derecha, con catéter con extremo distal en vena cava superior.
Impresión: Tromboembolismo de aspecto agudo de la rama de la arteria pulmonar para el lóbulo inferior izquierdo con extensión a los segmentos descritos, sin signos de sobrecarga ventricular derecha. Asocia la presencia de focos de condensación con las características de infartos pulmonares.